TC DE TÓRAX
DESCRIPCIÓN DE HALLAZGOS: Árbol tráqueo-bronquial principal permeable. El examen muestra múltiples micronódulos de distribución perilinfática, afectando superficie pleural, cisuras, y intersticio peribroncovascular, de localización bilateral, predominantemente en lóbulos superiores y segmento superior de lóbulos inferiores, mayor a derecha. Algunos nódulos son de mayor tamaño y miden hasta 8 mm. Linfonodos aumentados de tamaño, agrupados en mediastino y en zonas hiliares, de distribución simétrica, que alcanzan hasta los 15 mm de diámetro menor, de contornos bien delimitados, homogéneos, sin calcificaciones o signos de necrosis. No se observa derrame pleural. Corazón de tamaño normal. Grandes vasos mediastínicos de trayecto y calibre normal. Hernia de Bochdalek pequeña a izquierda,. Signos de daño hepático crónico y algunas adenopatías abdominales. Esplenomegalia.
IMPRESIÓN DIAGNÓSTICA: Linfoadenopatias mediastinicas e hiliares bilaterales, asociado a micronódulos pulmonares de distribución perilinfática, compatible con una sarcoidosis.